Hallazgos:
Tráquea y bronquios fuentes permeables. Secreciones en bronquios fuentes y leve dilatación bronquial cilíndrica en los lóbulos inferiores. Algunas opacidades en vidrio esmerilado subpleurales posteriores y bilaterales, con predominio a derecha, sin cambios en prono, que se asociada a escasas bronquiolectasias por tracción a derecha. Banda atelectásica del lóbulo inferior derecho. No se observa condensación, nódulos, derrame pleural ni neumotórax. No se observa linfonodos mediastínicos mayores de 10 mm. Corazón de tamaño normal. Sin derrame pericárdico. Tronco de arteria pulmonar de calibre normal, mide 26 mm. Aorta de trayecto y calibre normal. Ateromatosis parcialmente calcificada en aorta y vasos coronarios, de superficie irregular en el arco. Esqueleto torácico sin lesiones óseas destructivas. Espondilosis de columna vertebral. Pequeños nódulos hipodensos tiroideos.

Impresión:
Estudio sin evidencia de diseminación. Cambios fibróticos pulmonares bilaterales incipientes. Ateromatosis aortocoronaria. Pequeños nódulos tiroideos.